Tomografía computada de tórax

Hallazgos:
Examen técnicamente adecuado, con buena opacificación de la arteria pulmonar y sus ramas. No se observan defectos de llene en el árbol arterial pulmonar compatibles con trombos. Tronco de la arteria pulmonar de23 mm de diámetro. Cámaras cardiacas de tamaño conservado, con relación VD/VI < 1. Grandes vasos mediastínicos sin alteraciones. No se observan linfonodos mediastínicos aumentados de tamaño. Superficies pleurales y pericardio sin alteraciones. Árbol traqueo-bronquial principal permeable. Pulmones moderadamente insuflados, muestran opacidades lineales bibasales, que impresionan corresponder a hipoinsulación, y algunas áreas bilaterales de enfisema centrolobulillar No se observan imágenes de condensación ni nódulos. Severa escoliosis de convexidad derecha.

Impresión:
Examen sin evidencias de tromboembolismo pulmonar. Escoliosis de convexidad derecha.